Informe de TC de tórax
Descripción de hallazgos: Vía aérea central permeable. Bronquiectasias varicosas aisladas en segmento anteromedial del LII. No se observa focos de condensación ni vidrio esmerilado. Tampoco se observa nódulos sospechosos. Corazón de tamaño normal. Calcificaciones coronarias. Pericardio fino. Granes vasos mediastínicos de trayecto y calibre normal. Origen común de tronco braquicefálico derecho y ACC izquierda como variante. Placas de ateroma calcificadas en pared de aorta descendente. No se observa adenopatías mediastínicas. Superficies pleurales sin alteraciones. Cálculo de 13 mm en la vesícula biliar. Calcificación de 3 mm en espacio de Morrison, de aspecto residual. No se observa lesiones óseas destructivas. Cambios degenerativos de la columna, mayor en porción cervical.
Impresión: Sin evidencia de neumonía. Bronquiestasias aisladas en el LII. Ateromatosis aortocoronaria. Colecistolitiasis.